Tomografía computada de tórax
Hallazgos: Arbol tráqueo bronquial principal permeable. Pulmones sin imágenes de condensación. Nódulo sólido subpleural de 4 mm en el lóbulo medio sugerente de linfonodo y pequeños nódulos bilaterales sin cambios. Atelectasias subsegmentarias en el lóbulo inferior derecho y lóbulo medio. Superficies pleurales y pericardio sin alteraciones. Corazón de tamaño normal. Grandes vasos mediastínicos de calibre y trayecto normales. No se observa linfonodos mediastínicos aumentados de tamaño. Linfonodos axilares bilaterales sin variaciones. Esqueleto torácico sin lesiones traumáticas ni destructivas. Cambios degenerativos en columna dorsal.
Impresión diagnóstica: Examen sin variaciones respecto a TC previa.